TC de tórax

Hallazgos:
Se obtiene contraste adecuado de la arteria pulmonar y sus ramas. No se observa imagen de trombo. Tronco de la artéria pulmonar de calibre normal. Relación VD/VI menor a 1. Árbol tráqueo-bronquial principal permeable. Aorta de calibre normal, con placas calcificadas a nivel del arco. Pulmones hipoinsuflados, sin sombras de condensación ni nódulos. Fina banda atelectásica en el segmento superior del lóbulo inferior izquierdo. No se observa derrame pleural. No se observa linfonodos mediastínicos aumentados de tamaño.

Impresión diagnóstica:
Examen sin hallazgos de tromboembolia pulmonar. Ateromatosis calcica aortica.